INFORME DE TC DE TÓRAX

DESCRIPCIÓN DE HALLAZGOS:
Leve artefacto de movimiento respiratorio, que degrada la calidad de imagen. Adecuado contraste de arteria pulmonar y ramas principales. La arteria pulmonar mide 28 mm y no se observan imágenes endoluminales sugerentes de trombos. Corazón de tamaño normal, con relación ventrículo derecho-ventrículo izquierdo menor a 1. Calcificaciones en arterias coronarias y en planos valvulares aórtico y mitral. No se observa derrame pericárdico. Aorta de calibre conservado, con placas de ateroma parietales calcificadas y en troncos supraaórticos. No se observan linfonodos mediastínicas aumentados de tamaño. No se observa derrame pleural ni neumotórax. Tráquea y bronquios fuentes permeables. Importante ascenso diafragmático derecho. Además, se observa una hernia diafragmática anterior, con defecto de aproximadamente 60 mm y una pequeña hernia posterior, ambas con contenido adiposo . Pequeño foco de condensación en el segmento basal lateral del lóbulo inferior derecho. Opacidades nodulares centrolobulillares en vidrio esmerilado en lóbulo inferior izquierdo y língula Bandas atelectásicas en lóbulo medio y lóbulos inferiores. Glándula tiroides aumentada de tamaño en forma difusa, con una calcificación en el lóbulo izquierdo. Hernia hiatal por deslizamiento.

IMPRESIÓN:
Examen sin evidencias de tromboembolismo pulmonar. Pequeño foco de condensación basal derecho y opacidades nodulares en vidrio esmerilado pulmonares izquierdas, de aspecto inflamatorio. Ateromatosis cálcica aórtica, de troncos supraaórticos y arterias coronarias. Bocio difuso.